Tomografía computada de tórax

Hallazgos:
Árbol tráqueo-bronquial principal permeable. Pulmones bien insuflados, sin imágenes de condensación ni nódulos. No se observa derrame pleural. Grandes vasos mediastínicos de trayecto y calibre normal. Aorta toracica de calibre normal, leve calcificación de pared inferior del arco aórtico y de la aorta descendente. No se observan calcificaciones en la raíz aórtica. Calcificación de los tres vasos coronarios. No se observa linfonodos mediastínicos aumentados de tamaño. Corazón de tamaño normal. No hay contacto de estructuras cardiacas ni grandes vasos con el esternon.

Impresión:
Ateromatosis en arco aórtico y arterias coronarias.